TC de tórax

Hallazgos:
Tráquea y bronquios permeables. Pequeño traqueocele derecho. Parénquima pulmonar de estructura normal, sin focos de condensación ni nódulos sospechosos. Opacidades hipoventilatorias basales posteriores. Superficies pleurales normales, sin derrame. Grandes vasos de trayecto y calibre conservado. Placa de ateroma calcificada en la pared aórtica. Corazón de tamaño normal. Pericardio sin alteraciones. Linfonodos hiliares y mediastínicas de tamaño normal.

Impresión:
Examen sin hallazgos significativos.